Informe de TC de tórax

Hallazgos:
Árbol tráqueo-bronquial principal permeable. Grandes vasos mediastínicos de trayecto y calibre normal, con placas parietales calcificadas. Catéter de hemodiálisis yugular derecho con extremo en vena cava superior y pequeña imagen sospechosa de trombo pericatéter. Persiste imagen de condensación basal posterior derecha de contornos bien definidos asociada a derrame pleural con engrosamiento nodular difuso de la pleura mediastínica y costal. Engrosamiento reticular asociado a bronquioloectasias en lóbulo superior izquierdo y segmento superior del LII, sin cambios. No se observa linfonodos mediastínicos aumentados de tamaño. Corazón aumentado de tamaño. Catéter de hemodiálisis con extremo distal en vena cava superior. Suturas metálicas de esternotomía indemnes

Impresión diagnóstica:
Condensación basal posterior derecha. Derrame pleural derecho con engrosamiento nodular. Se sugiere evaluación histológica.